Informe de TC de tórax
Hallazgos: Árbol traqueo-bronquial principal permeable. Parénquima pulmonar sin imágenes de condensación ni nódulos mayores de 4 mm. Bandas atelectásicas subsegmentarias basales izquierdas. Corazón de tamaño normal. Leve derrame pericardico de hasta 3 mm de espesor. Grandes vasos mediastínicos de trayecto y calibre normales No se observan linfonodos mediastínicos aumentados de tamaño. No se observa derrame pleural. Esqueleto torácico sin lesiones óseas destructivas.
Impresión: Examen sin hallazgos patológicos